HALLAZGOS: Vía aérea principal permeable, con leve engrosamiento difuso de sus paredes. No se observa focos de condensación. Persiste compromiso pulmonar difuso caracterizado por opacidades reticulares de predominio periférico y basal, con áreas de vidrio esmerilado, bronquiolectasias por tracción, sin panalización y algunos lobulillos basales que sugieren atrapamiento aéreo, que no ha variado significativamente en extensión. El nódulo pulmonar sólido del segmento anterior del lóbulo superior izquierdo (imagen 92) ha aumentado de tamaño, mide 5 mm y medía 3 mm. No han aparecido otros nódulos. No se observa derrame pleural. Grandes vasos mediastínicos permeables. El tronco arteria pulmonar mide 31 mm. Placas de ateroma parcialmente calcificadas parietales aórticas. Corazón de tamaño normal. Calcificaciones coronarias. No se observa derrame pericárdico. No se observa adenopatías mediastínicas. Reservorio en pared torácica derecha con catéter con extremo distal insinuado en aurícula derecha. No se identifica lesiones óseas destructivas.
IMPRESIÓN DIAGNÓSTICA: Nódulo pulmonar de lóbulo superior izquierdo de leve mayor tamaño que en examen previo. Enfermedad pulmonar difusa con fibrosis, estable. Leve dilatación del tronco arteria pulmonar. Ateromatosis aortocoronaria.